Hallazgos:
Aorta ascendente de trayecto normal, mide hasta 3,8 mm de diámetro mayor. El cayado aortico y aorta descendente presentan trayecto y calibre normales. No se identifican dilataciones aneurismáticas ni flaps de disección. No se identifican en el arbol arterial pulmonar defectos de llene endoluminales sugerentes de trombos. Corazón de tamaño normal. Presenta un aparente defecto de impregnación de contraste de la pared lateral del VI, que se hace mas evidente en fase portal. Arbol traqueo-bronquial principal permeable. Imagen quistica adyacente al aspecto posterolateral derecho de la traquea compatible con traqueocele. Pulmones adecuadamente insuflados, sin imágenes de condensación. Pericardio sin alteraciones. No se identifica derrame pleural. No se observan linfonodos mediastínicos aumentados de tamaño ni lesiones oseas de aspecto agresivo. Lesion focal hepática en el segmento VII, de 18 mm que presenta llene nodular y discontinuo del contraste.

Impresión:
Estudio negativo para síndrome aortico agudo y TEP. Defecto de perfusion de la pared lateral del miocardio del VI, podría corresponder a isquemia o ser artefactual, correlacionar con antecedentes clínicos y de laboratorio. Hemangioma hepático.